Informe de TC de tórax
Descripción de hallazgos: Arbol traqueo-bronquial principal permeable. Nódulos pulmonares sin cambios respecto a examen previo, el mayor de ellos lingular, de 8 mm. No se observan imágenes de condensación. No se observan linfonodos mediastínicos aumentados de tamaño. Corazón de tamaño normal. Pericardio sin alteraciones. Grandes vasos mediastínicos son de trayecto y calibre normal. Leve ateromatosis calcificada de arterias aorta y coronarias. No se observa derrame pleural. Esqueleto torácico sin alteraciones. Quistes hepáticos.
Impresión: Nódulos pulmonares sin cambios respecto a exámenes previos.